DESCRIPCIÓN DE HALLAZGOS: Tráquea y bronquios fuentes principales permeables. Grandes vasos mediastínicos de calibre y trayecto conservado. Pulmones bien insuflados. Se observan imágenes reticulares intralobulillares de predominios subpleural y basal asociado a bronquiectasias por tracción y panalización. No se observan focos de atrapamiento aéreo o nódulos. Linfonodo hiliar derecho calcificado. No observo otros linfonodos aumentados de tamaño. Calcificaciones parietales a nivel del arco aórtico. Llama la atención leve neumomediastino paratraqueal, en relación a las estructuras del hilio derecho y superior. Corazón de tamaño conservado. Arterias bronquiales dilatadas.
IMPRESIÓN: Enfermedad pulmonar intersticial difusa con patrón UIP. Leve neumomediastino.